Informe de TC de tórax
Hallazgos: Numerosas engrosamientos nodulares, algunos de aspecto polipoideo, en tráquea, bronquios principales y en algunos bronquios segmentarios y subsegmentarios bilaterales, sin determinar estenosis significativa de la vía aérea proximal. No se observa imágenes de condensación. Nódulos pulmonares bilaterales sólidos, algunos subpleurales y con uno de mayor tamaño de hasta 14 mm en el segmento basal posterior del lóbulo inferior derecho (imagen 199), lobulados y de contornos bien delimitados. Pericardio sin alteraciones. No se observa derrame pleural. Corazón de tamaño normal. Grandes vasos mediastínicos de calibre y trayecto conservados. Ateromatosis aórtica parcialmente calcificada. Troncos supraaórticos de configuración habitual, con algunas placas ateromatosas calcificadas en el origen de arteria subclavia izquierda. Algunos linfonodos mediastínicos calcificados. Loa ganglios hiliares levemente aumentados de tamaño. Adenopatías intrapulmonares en el LII. Adenopatías cervicales inferiores y axilares derechas de hasta 11 mm. Linfonodo paracardíaco derecho de 8 mm. No se observan lesiones óseas infiltrativas ni destructivas en el esqueleto torácico.
Impresión: Adenopatías intrapulmonares, hiliares, paracardiaca, cervicales y axilares derechas. Nódulos pulmonares bilaterales con mayor probabilidad secundarios. Múltiples lesiones nódulares traqueobronquiales, que pueden corresponder a compromiso secundario linfoproliferativo. Considerar además dentro de las posibilidades una papilomatosis traqueo-bronquial. Ateromatosis aórtica y de vasos supraaórticos.